TOMOGRAFÍA COMPUTADA DE TÓRAX

HALLAZGOS:
Examen técnicamente adecuado, con buena opacificación de arterias pulmonares y sus ramas. No se observan defectos de llene en el árbol arterial pulmonar compatible con trombo. Tronco de la arteria pulmonar de 24 mm de diámetro. Grandes cámaras cardíacas de tamaño normal, con relación VD/VI menor a uno. Grandes vasos mediastínicos de trayecto y calibre normal. Placas aórticas y coronarias con calcificaciones parietales. Dilataci{on de arterias bronquiales. No se observan linfonodos mediastínicos aumentados de tamaño. No se observa derrame pleural. Arbol traqueo-bronquial permeable con engrosamiento de paredes bronquiales. Persisten múltiples bronquiectasias bilaterales, algunas con impactación mucosa de predominio en língula y lóbulo inferior izquierda., donde impresionan haber aumentado en cantidad. Ha disminuido el vidrio esmerilado parcheado aunque persiste tenuemente asociado a menor volumen pulmonar y a opacidades nodulares centrolobulillares bilaterales de morfología en árbol en brote similar que en examen previo. Atelectasias de aspecto cicatricial que predomina en lóbulos superiores, sin cambios significativos. Nódulos tiroideos bilaterales el mayor en lóbulo tiroideo izquierdo que mide 7 mm, aparentemente de similar tamaño que en examen previo. Lesión focal renal izquierda de 11 mm con densidad grasa que impresiona angiomiolipoma.

IMPRESIÓN:
Examen sin evidencias de tromboembolismo pulmonar. Bronquiectasias y atelectasias bilaterales de aspecto cicatriciales asociado a signos de enfermedad y obstrucción de la vía aérea distal con nódulos centrolobulillares bilaterales y con áreas en vidrio esmerilado que han disminuido levemente respecto a estudio previo. Resto sin cambios significativos respecto a examen previo.